Informe de TC de tórax
Antecedentes: Enfisema subcutáneo. Neumotórax. Control.
Hallazgos: Tubo traqueal bien situado. Tráquea y bronquios permeables. No se observan lesiones bronquiales. Neumotórax derecho entre 15- 20% del volumen del hemitórax. Tubo de drenaje pleural derecho ingresando por el tercio medio, en la cisura menor y apoyado en el lóbulo inferior derecho. Reacción parenquimatosa adyacente de condensación. Pequeñas imágenes quísticas subpleurales, la más evidente de ellas en el lóbulo superior hacia posterior de 12 mm. Adherencia pleural anterior basal derecha. Pequeños focos de condensación bilateral y vidrio esmerilado, el mayor de ellos en el lóbulo superior izquierdo. Leve derrame pleural bilateral mayor izquierda y atelectasia pasiva de lóbulos inferiores. Aorta torácica y arteria pulmonar de calibre conservado. Placas de ateroma complejas en la pared aórtica. Corazón de tamaño normal. Extenso enfisema de las partes blandas en la pared torácica y el mediastino. No se observan colecciones. Tubos de drenaje periesofágico en la región inferior.
Impresión diagnóstica: Neumotórax derecho leve. Extenso enfisema de las partes blandas de la pared torácica y el mediastino. Tubo de drenaje pleural en la cisura menor, apoyado en el lóbulo inferior derecho. Condensación adyacente. Pequeñas bulas parenquimatosas derechas. Derrame pleural bilateral mayor izquierda y atelectasia pasiva de lóbulos inferiores. Focos de condensación bilaterales, de aspecto inflamatorio.